Hallazgos: Examen técnicamente adecuado, con buena opacificación de la arteria pulmonar y sus ramas. Defecto de llene en la arteria pulmonar para el lóbulo inferior izquierdo, compatible con trombo, con repermeabilización hacia distal. Tronco de la arteria pulmonar de 28 mm de diámetro. Cámaras cardiacas de tamaño conservado, con relación VD/VI < 1. Grandes vasos mediastínicos de trayecto y calibre normal. Ateromatosis cálcica en aorta y vasos supraaórticos. No se observan linfonodos mediastínicos aumentados de tamaño. Superficies pleurales y pericardio sin alteraciones. Árbol traqueo-bronquial principal permeable. Atelectasia del segmento anterior del lóbulo superior derecho, asociada a cicatrices irradiadas desde el hilio, de aspecto secuelar. Al menos 6 nódulos sólidos en el segmento superior del lóbulo inferior derecho, No se observan imágenes de condensación. Fractura en cuña anterior de cuerpos vertebrales de T6, L1 y L2, de aspecto osteoporótico.
Impresión diagnóstica: Tromboembolismo de la arteria para el lóbulo inferior izquierdo, sin signos de hipertension pulmonar ni sobrecarga derecha. Cambios parenquimatosos apicales izquierdos de tipo secuelar. Pequeños nódulos en el segmento superior del lóbulo inferior izquierdo, de etiología indeterminada. Ateromatosis aortica. Fracturas de aspecto osteoporóticas de vértebras T6, L1 y L2.